Informe de TC de tórax
Hallazgos: Vía aérea principal permeable. No se identifican focos de condensación, ni nódulos. Superficies pleurales lisas. No se identifica derrame pleural. Corazón de tamaño normal. Grandes vasos del mediastino de calibre normal. No se identifican adenopatías del mediastino. Esqueleto óseo torácico sin alteraciones.
Impresión: Examen sin hallazgos de significado patológico.